Hallazgos:
Examen técnicamente adecuado, con buena opacificación de la arteria pulmonar y sus ramas, sin embargo existe presencia de artefacto de movimiento lo que degrada la interpretación de la imagen. No se observan defectos de llene en el árbol arterial pulmonar compatibles con trombos. Tronco de la arteria pulmonar de 27 mm de diámetro. Cámaras cardiacas de tamaño aumentado, con relación VD/VI < 1. Grandes vasos mediastínicos sin alteraciones. No se observan linfonodos mediastínicos mayores a 10 mm en su eje menor. Leve a moderado derrame pleural a derecha y leve derrame pleural a izquierda, asociado a atelectasias pasivas segmentarias del lóbulo inferior derecho. Moderado derrame pericárdico Árbol traqueo-bronquial principal permeable, Focos de condensación parcheados con áreas de vidrio esmerilado asociado en ambos campos pulmonares, comprometiendo todos sus lóbulos, los cuales presentan una distribución relativamente simétrica y predominante central, con respecto subpleural y de mayor cuantía en ambos lóbulos superiores. Presencia de várices peri-esofágicas. Esqueleto torácico sin lesiones traumáticas ni infiltrativas evidentes.

Impresión diagnóstica:
Los hallazgos descritos en el parénquima pulmonar, pueden corresponder a focos de hemorragia alveolar difusa. Leve a moderado derrame pleural a derecha y leve a izquierda. Aumento del tamaño cardiaco. Moderado derrame pericardico. Varices periesofágicas.